Tomografía computada de tórax
Hallazgos: Tráquea y bronquios permeables. Secreción en el lumen traqueal. Enfisema centro lobulillar y paraseptal con bulas apicales. Hay una bula intraparenquimatosa en el lóbulo inferior derecho de 2.7 cm. Pequeño nódulo pulmonar de 3 mm. en el lóbulo medio. En las bases pulmones se observa un reticulado periférico del parénquima asociado a discreto aumento de densidad en vidrio esmerilado, que puede corresponder a signos de leve enfermedad intersticial. Grandes vasos de configuración y calibre normal. La aorta ascendente mide 3.1 y la descendente 2.5. Placas de ateroma calcificadas en cayado aórtico y aorta descendente. Algunas placas se relacionan con el origen de los troncos supraaórticos. Ateromatosis de arterias coronarias. Corazón de tamaño normal. No se observa derrame pericárdico. Linfonodo hiliar y mediastínico de tamaño normal.
Impresión diagnóstica: Enfisema pulmonar. Pequeño nódulo pulmonar en el lóbulo medio, más probablemente benigno. Ateromatosis aórtica y de arterias coronarias.